HALLAZGOS:
Árbol traqueobronquial principal permeable. Leve engrosamiento bronquial y bronquiolectasias cilíndricas en lóbulo medio y língula con impactaciones mucosas, sin mayores cambios. No se observa focos de condensación. Opacidad nodular en vidrio esmerilado apical derecha (imagen 51), que no presenta cambios. Los nódulos observados en el segmento basal anterior del lóbulo inferior derecho (imagen 210) se encuentran de menor tamaño y densidad. Han aparecido pequeñas opacidades nodulares en vidrio esmerilado centrolobulillares en el segmento basal lateral del lóbulo inferior izquierdo (imagen 209). Atelectasia cicatricial parcial del segmento superior del lóbulo inferior izquierdo y cambios de aspecto secuelar actínico en la periferia de la língula. Sin derrame pleural. Trazas de enfisema centrolobulillar y enfisema paraseptal leve en el lóbulo inferior derecho, sin cambios. Grandes vasos mediastínicos permeables, menor calibre de la vena yugular interna derecha, posiblemente secuelas de trombosis. Ateromatosis calcificada y no calcificada de aorta, vasos supraaórticos y arterias coronarias. Corazón de tamaño normal, sin derrame pericárdico. Aumento de grosor de las paredes del VI. Calcificaciones en el anillo mitral. No se observa adenopatías mediastínicas. Calcificaciones en el tejido mamario bilateral, de hasta 6 mm. Reservorio de quimioterapia en hemitórax derecho con extremo distal en vena cava superior. Sin lesiones óseas de aspecto agresivo. Nódulos hipodensos tiroideos bilaterales. Pequeñas hernias diafragmáticas posteriores bilaterales con contenido adiposo, sin signos de complicación.

IMPRESIÓN:
Sin evidencias de diseminación secundaria. Resolución casi completa de los nódulos basales derechos y aparición de otros de similares características basales izquierdos, posiblemente inflamatorios. El resto del estudio no presenta variaciones significativas.